Tomografía computada de tórax
Hallazgos: Árbol tráqueo bronquial principal permeable. No se demuestra bronquiectasias. Corazón de tamaño normal. No observo derrame pericárdico. Aorta y troncos supra aórtico principal de calibre conservado. Ateromatosis cálcica de la aorta. No se identifica linfonodos mediastínicos mayores de 10 mm. No observo focos de condensación. Atelectasias lineales subsegmentarias bi basales. Nódulo pulmonar de 3 mm de diámetro ubicado en el segmento basal posterior del lóbulo inferior izquierdo. No observo derrame pleural ni neumotórax. El examen en ventana ósea no evidencia hallazgos relevantes que consignar.
Impresión: Nódulo pulmonar a izquierda de naturaleza indeterminada. Atelectasias lineales subsegmentarias bibasales.